Informe de TC de tórax

Hallazgos:
Tráquea y bronquios principales permeables. No se observan focos de condensación. En el segmento apical de lóbulo superior derecho se observa un nódulo sólido, espiculado, que mide 15 x 14 x 18 mm en sus ejes transverso, anteroposterior y longitudinal respectivamente, asociado a retracción del parénquima adyacente. Bandas atelectásicas en lóbulo inferior izquierdo. No se observa derrame pleural. Corazón de tamaño normal. Superficie pericárdica sin alteraciones. Grandes vasos mediastínicos de calibre conservados. Múltiples placas de ateromas calcificados en vasos supraaórticos, aorta y en arterias coronarias. Adenopatías hiliares derechas dispuestas en un conglomerado, de aproximadamente 38 x 37 mm, con extensión al mediastino paratraqueal inferior derecho, comprimiendo las estructuras vasculares adyacentes; adenopatías paratraqueales inferiores derechas, prevascular derecha y cervicales ipsilaterales. No se observa lesiones óseas destructivas en el esqueleto torácico. Cambios degenerativos dorsales Hernia hiatal por deslizamiento con fondo gástrico ascendido al tórax. Engrosamiento nodular suprarrenal izquierdo de 12 mm.

Impresión diagnóstica:
Nódulo pulmonar en lóbulo superior derecho de aspecto neoplásico, asociado a múltiples adenopatías hiliares, mediastínicas y cervicales ipsilaterales. Hernia hiatal. Ateromatosis aórtica, en vasos supraaórticos y coronarias.